Tomografía computada de tórax

Hallazgos:
Vía traqueo-bronquial principal permeable. Pulmón izquierdo disminuido de volumen, con ascenso del hemidiafragma ipsilateral. No se observa imágenes de condensación ni nódulos. Atelectasia de segmentos basal posterior y basal lateral del lóbulo inferior izquierdo. Leve derrame pleural bilateral. Superficie pleural y pericardio sin alteraciones. Grandes vasos mediastínicos de calibre trayecto normales. Aorta elongada. Prótesis endovascular en aorta descendente. Corazón de tamaño normal. No se observa linfonodos mediastínicos ni hiliares aumentados de tamaño. Hernia hiatal, con ascenso de asas enterales hacia el tórax y moderada cantidad de líquido adyacente sin identificarse colecciones. Aisladas burbujas de gas en mediastino paracardíacas izquierdas, de aspecto residual postquirúrgico. Fractura de cuerpo vertebral de T9 y fracturas de T12 a L3. Secuelas de fracturas costales izquierdas. Presencia del estimulador medular.

Impresión:
Hernia hiatal, con ascenso de asas intestinales al tórax y cambios inflamatorios en el mediastino. Leve derrame pleural bilateral. Atelectasia del segmento basal posterior y basal lateral del lóbulo inferior izquierdo. Fracturas vertebrales y costales izquierdas antiguas.